Hallazgos:
Árbol traqueo-bronquial principal permeable. A nivel del bronquio principal derecho se observa una imagen nodular con aspecto de secreción adherida. Ha aumentado el enfisema de partes blandas del hemitorax izquierdo, axilar y cervical prevertebral ipsilaterales, asociado a enfisema mediastínico, a nivel retroesternal.. Defecto parietal torácico de 5 mm en el cuarto espacio intercostal izquierdo, trayecto de tubo de drenaje pleural retirado. Ha disminuido el neumotórax izquierdo, con expansión pulmonar incompleta. Las áreas de condensación han desaparecido, persiste vidrio esmerilado difuso y engrosamiento septal de menor definición en comparación con examen previo. Persiste foco de relleno alveolar y vidrio esmerilado en relación al bronquio superior derecho adyacente a conglomerado de adenopatias paratraqueales derechas con calcificacion distrofica, persiste además una opacidad aplanada nodular en la periferia del segmento posterior del LSD. Los focos en vidrio esmerilado y el nódulo sólido redondeado, de 11 mm en el segmento lateral del LID, no presentan cambios significativos. En este control se aprecia más definido el enfisema buloso paraseptal bilateral, asociado a enfisema centrolobulillar bilateral. Nódulo cavitado de 9 mm en segmento anterior del LSI. Imagen aérea de pared definida de 34 mm. en hilio pulmonar izquierdo, posiblemente un neumatocele. Superficies pleurales y pericardio sin alteraciones. Corazón de tamaño normal. Grandes vasos mediastínicos de trayecto y calibre normales. La aorta ascendente mide 33 mm y el tronco de la arteria pulmonar 26 mm. Las adenopatías confluentes mediastínicas antes descritas permanecen estables. Reservorio en las partes blandas del hemotórax izquierdo, con catéter venoso continuo insinuado en la vena cava superior. Esqueleto torácico sin lesiones. En el polo superior del riñón izquierdo se observa una lesión redondeada, bien delimitada de 39 mm y -2 UH de atenuación, sugerente de un quiste renal.

Impresión:
Disminución del neumotórax izquierdo y del edema pulmonar ex vacuo previamente descritos. Estabilidad del foco de relleno alveolar del LSD adyacente a conglomerado de adenopatias paratraqueales, que según antecedentes corresponde a neoplasia primaria, nódulo solido del LID y cavitado del LSI sugerente de implantes. Enfisema buloso pulmonar bilateral. Opacidad difusa en vidrio esmerilado que plantea infección por germen oportunista y reacción a drogas entre otras posibilidades.